Informe de TC de tórax

Descripción de hallazgos:
Tráquea y bronquios principales permeables y de calibre normal. En el parénquima pulmonar persisten los múltiples nódulos pulmonares bilaterales compatibles con metástasis, que no han variado de tamaño al comparar con estudios previos de del 2009. No observo aparición de nuevos nódulos. Superficies pleurales normales. Grandes vasos de configuración y calibre normal. Ateromatosis aórtica de arterias coronarias. Corazón de tamaño normal. No se observan linfonodos hiliares o mediastínicos aumentados de tamaño. No se observan adenopatías cervicales. Cambios degenerativos de columna dorsal.

Impresión:
Nódulos pulmonares sin variaciones significativas al comparar con estudios previos.